Informe de TC de tórax
Hallazgos: Tráquea y bronquios centrales permeables. En el parénquima pulmonar ha disminuido los focos de relleno alveolar que se visualizaban en examen del 9 de febrero, persistiendo desde extensa área de aumento de densidad en vidrio esmerilado y patrón reticular bilateral difuso. También persisten algunas bronquiectasias por tracción y en el lóbulo inferior derecho se han agregado escasas áreas de relleno alveolar de ubicación subpleural. No se observan nódulos pulmonares. Bula apical derecha de 2.6 cm. de diámetro. En el segmento posterior del lóbulo inferior derecho se observa una imagen aérea quística de 15 mm. No se observa derrame pleural. En el mediastino los grandes vasos tienen configuración y calibre normal. Ateromatosis cálcica de la aorta y de arterias coronarias. Corazón de tamaño conservado. Calcificaciones del anillo valvular mitral. Leve a moderado neumomediastino que se ubica por delante del corazón y de los grandes vasos. No se observan colecciones. Linfonodos mediastínicos de tamaño normal. Tubo traqueal bien situado.
Impresión: Regresión parcial de las alteraciones pulmonares visualizadas en examen previo con persistencia del patrón reticular y condensación en lóbulo inferior derecho. Ateromatosis cálcica de aorta y arterias coronarias. Neumomediastino.